Tomografía computada de tórax
Descripción de hallazgos: Arteria pulmonar adecuadamente contrastada, de calibre normal. No se observan defectos de llene sugerentes de tromboembolismo pulmonar. Aorta permeable, de calibre normal, con algunas placas calcificadas en su pared. Corazón de tamaño normal, con relación VD/VI < 1. Calcificaciones de arterias coronarias. Tráquea y bronquios principales permeables. Adenopatía subcarinal calcificada, de 15 mm de diámetro. En ambos lóbulos superiores se observan condensaciones con calcificaciones en su interior, de aspecto residual, que producen retracción de la pleura adyacente. En el segmento superior del lóbulo inferior derecho se observa una condensación asociada a áreas quísticas de enfisema en su espesor y algunas calcificaciones. Imágenes reticulares en la periferia del lóbulo inferior izquierdo y región anterior del lóbulo medio derecho. No se observa derrame pleural ni neumotórax. Se observan al menos diez lesiones hepáticas hipodensas que realzan en anillo, la mayor de ellas en el segmento VII mide 30 mm. Nódulo suprarrenal izquierdo de 21 mm de diámetro mayor, hipodenso, con realce periférico. Lesión hipodensa nodular en el polo inferior del riñón izquierdo, parcialmente caracterizable en este estudio. Adenopatías retroperitoneales de hasta14 mm de diámetro, con realce heterogéneo.
Impresión: Examen negativo para TEP. Condensaciones de aspecto secuelar en ambos lóbulos superiores, probablemente en el contexto de TBC. Condensación en lóbulo inferior derecho, considerar entre los diagnostico diferenciales lesión neoplásica y TBC. Lesiones focales hepáticas, nódulo suprarrenal izquierdo y adenopatías retroperitoneales compatibles con implantes secundarios. Lesión nodular renal izquierda, que podría corresponder a implante secudario o a una lesión secuelar. Ateromatosis cálcica aórtica y coronaria. /addendum 3/31/2010 Addendum escrito por: Dra. [NOMBRE] - s costales compatibles con implantes secundarios.